HALLAZGOS: Vía aérea principal permeable. No se observan focos de condensación. Dos nódulos descritos en tomografía computada de diciembre del 2009 no presentan variaciones. Nódulo en el segmento lateral del lóbulo medio de 4 mm, en vidrio esmerilado ya presente en estudio previo, sin cambios significativos. Imágenes aisladas de enfisema paraseptal y centrolobulillar. Superficies pleurales y pericardio sin alteraciones. Cisura accesoria izquierda. Silueta cardíaca de tamaño normal. Grandes vasos mediastínicos de calibre y trayecto normal. El tronco de la arteria pulmonar mide 20 mm. Pequeñas placas de ateroma calcificadas en el arco aórtico, no significativas. Los linfonodos paracardíacos descritos en estudio previo han disminuido de tamaño, actualmente miden 7 mm de diámetro menor. No se observa linfonodos mediastínicos mayores a 10 mm. No se observa lesiones óseas traumáticas ni destructivas. Pequeña hernia hiatal por deslizamiento.
IMPRESIÓN DIAGNÓSTICA: Nódulos pulmonares bilaterales de naturaleza indeterminada, estables. Disminución de tamaño de las adenopatías paracardíacas derechas. Enfisema pulmonar. Ateromatosis aórtica.